TC de tórax
Hallazgos: Árbol traqueo-bronquial principal permeable. Bronquiectasias de predominio cilíndrico en ambos campos pulmonares, con mayor representación hacia ambos lóbulos inferiores, asociado a engrosamiento de la vía aérea distal e imágenes de impactación mucosa. Opacidades en vidrio esmerilado hacia el segmento apicoposterior del lóbulo superior izquierdo y língula. Nódulo de 7.5 mm en el segmento apical del lóbulo superior derecho (imagen 139). También son visibles otros dos nódulo, uno en el mismo segmento de 4.5 mm, de disposición subpleural (imagen 117) y otro paracisural izquierdo de 4 mm (imagen 139/). Nódulo de 6 mm en el lóbulo inferior izquierdo (imagen 154). En el segmento medial del lóbulo medio se observan algunos nódulos centrolobulillares. Engrosamiento pleural discontinuo hacia el aspecto posterior de los arcos costales de segmentos dorsales medios de forma bilateral. No se observa derrame pericardio. Corazón de tamaño normal. Grandes vasos mediastínicos de trayecto y calibre normales. Adenopatía mediastínica subaórtica de hasta 10 mm. (Grupo 5). Esqueleto torácico sin lesiones traumáticas ni infiltrativas evidentes.
Impresión: Bronquiectasias bilaterales de predominio cilíndrico con cambios inflamatorios e impactación mucosa. Leves cambios inflamatorios del parénquima y de la vía aérea distal. Pequeños nódulos pulmonares inespecíficos. Adenopatía mediastínica, con mayor probabilidad reactiva.